Tomografía computada de tórax
Hallazgos: Cambios postquirúrgicos en el hemitórax izquierdo, con tubo pleural ingresando por tercio medio y extremo distal en receso pleural basal medial izquierdo. Extenso enfisema de las partes blandas del hemitórax izquierdo con extensión cervical y abdominal. Tráquea y bronquios principales permeables, con tubo endotraqueal a 47 mm de la carina. Moderado neumotórax apica izquierdo, en contexto postquirúrgico. Disminución del derrame pleural izquierdo actualmente moderado, con hiperdensidad espontánea de calibre con contenido hemático, especialmente hacia la base. Persiste sin cambios significativos el derrame pleural loculado a derecha, han aparecido algunas áreas en la base de compromiso del tejido adiposo extrapleural. Resto del estudio sin cambios.
Impresión diagnóstica: Moderado hemoneumotórax izquierdo. Enfisema de partes blandas cervical y toracoabdominal izquierdo. Resto del examen no muestra cambios significativos que consignar.